HALLAZGOS: Árbol traqueo bronquial principal permeable. No se observan imágenes de condensación. Nódulo de 5 mm en segmento apical del lóbulo superior derecho (imagen 60, serie 2). Superficies pleurales y pericardio sin alteraciones. No se observa derrame. Corazón de tamaño normal. Grandes vasos mediastínicos de trayecto y calibre conservado. El tronco de la arteria pulmonar mide 27 mm de diámetro. Reservorio de quimioterapia en región supraclavicular derecha, con extremo distal en vena cava superior. No se observa linfonodos mediastínicos aumentados de tamaño. Linfonodo axilar izquierdo de 8 mm de diámetro menor. No se observan lesiones óseas destructivas.
IMPRESIÓN: Nódulo pulmonar derecho,de naturaleza indeterminada. Linfonodo axilar izquierdo, inespecífico.